Tomografía computada de tórax

Descripción de hallazgos:
Signos de disección aórtica tipo B con flap de disección que se extiende hasta la aorta abdominal desde la aorta descendente proximal. No se observan signos de complicación actual, sin embargo el diámetro aórtico es de mayor calibre que en estudio anterior, por ejemplo en la región proximal de la aorta descendente donde medía 36 mm actualmente mide 41 mm y el mayor calibre actualmente se observa en la región inferior donde hay un trombo en el lumen falso y mide 49 mm, previamente medía 37 mm a este mismo nivel. Corazón sin cambios. No se observan adenopatías hiliares o mediastínicas. Tráquea y bronquios permeables. Parénquima pulmonar sin focos de condensación o nódulos sospechosos. Leve derrame pleural derecho. Atelectasia pasiva en el lóbulo inferior asociado al derrame. Electrodos marcapasos con extremo en aurícula y ventrículo derecho.

Impresión:
Disección aórtica tipo B con aumento del calibre de la aorta descendente según lo descrito. Leve derrame pleural derecho y atelectasia pasiva en el lóbulo inferior.